Tomografía computada de tórax

Hallazgos:
Árbol tráqueo-bronquial principal permeable. Grandes vasos mediastínicos de trayecto y calibre normal. Aorta torácica sin evidencias de hematoma mural agudo en la fase sin contraste inicial, es de calibre normal, está permeable, sin signos de disección. Pulmones bien insuflados, sin imágenes de condensación. Finas bandas atelectásicas bibasales, mayores a derecha. Pequeña imagen cálcica de 3mm en el segmento superior del lóbulo inferior derecho. No se observa derrame pleural. No se identifica linfonodos mediastínicos aumentados de tamaño. Corazón de tamaño en límite normal superior, sin signos de derrame pericárdico

Impresión:
Examen sin signos sugerentes de disección aórtica.